ANTECEDENTES CLÍNICOS:
Neoplasia de colon operado.

HALLAZGOS:
No se observan focos de condensación. Nódulo de 7 mm en el lóbulo medio sin cambios al comparar con estudio anterior. Banda atelectásica en el segmento medial del lóbulo medio. Superficies pleurales normales. Aorta torácica y arteria pulmonar de calibre conservado. Corazón de tamaño normal. Linfonodos hiliares y mediastínicos normales. Pequeña hernia hiatal por deslizamiento. Estructura ósea sin lesiones destructivas o infiltrativas.

IMPRESIÓN:
Pequeño nódulo pulmonar derecho sin cambios.